Informe de TC de tórax
Antecedentes clínicos: Tos y dolor torácico.
Hallazgos: Tráquea y bronquios permeables. Engrosamiento de paredes bronquiales en segmentos basales del lóbulo inferior derecho. En el segmento anterior del lóbulo inferior derecho se observan opacidades en vidrio esmerilado y algunas de relleno alveolar sin expansión ni disminución de volumen. La cisura adyacente de morfología normal. No se observan lesiones nodulares o masas. Superficies pleurales normales, sin engrosamientos o derrame. Corazón y grandes vasos de tamaño normal. Linfonodos hiliares y mediastínicos normales. Estructura ósea sin lesiones destructivas o infiltrativas.
Impresión: Opacidad focal en vidrio esmerilado en el lóbulo inferior derecho, que posiblemente corresponde a un foco infeccioso. Se sugiere controlar.